Tomografía computada de tórax
Hallazgos: Árbol traqueo-bronquial permeable. Secreciones en bronquio intermedio, que desaparecen post maniobra de tos. No se observan imágenes de condensación. Nódulo sólido de 5mm subcisural izquierdo, sin cambios respecto a estudio previo. Atelectasia del lóbulo medio, asociado a dilatación bronquial y 6 broncolitos de hasta 4 mm, sin cambios significativos. Quiste enfisematoso de 12 mm en el lóbulo superior e y trazas de enfisema centrilobulillar en pulmón izquierdo. Calcificación subpleural de 2 mm en el segmento apicoposterior del lóbulo superior izquierdo (imagen 101), sin cambios. Resto de las superficies pleurales y pericardio sin alteraciones. Corazón de tamaño normal. Grandes vasos mediastínicos de trayecto normal. Ateromatosis calcificada aórtica y de arterias coronarias. Linfonodos cervicales anteriores izquierdos de hasta 9 mm, sin cambios. No se observan linfonodos mediastínicos aumentados de tamaño. Lesión esclerótica en 6ta costilla derecha y en el arco anterior de la 1era costilla izquierda, de aspecto no agresivo, y una irregularidad cortical del arco anterior de la 7ma costilla derecha, sin cambios.
Impresión: Atelectasia crónica del lóbulo medio y broncolitos, sin cambios. Mínimo enfisema centrilobulillar izquierdo. Ateromatosis aorto-coronaria.